Tomografía computada de tórax

Hallazgos:
Válvula aórtica bicúspide sin rafe (tipo 0), con engrosamiento y calcificación severos de los velos, los que presentan limitada movilidad. Los diámetros de la raíz aórtica son: Anillo 20 Senos 33 Unión seno tubular 28 La aorta ascendente tubular mide 36 mm. Placa calcificada pequeña en la cara posterolateral izquierda de la aorta ascendente, no hay placas ateromatosas en la cara anterior de la aorta ascendente así como tampoco calcificaciones concéntricas. Arco aórtico de calibre normal con calcificación moderada, como variante se observa origen independiente de la arteria vertebral izquierda. Aorta descendente con ateroma leve no complicado. Tronco de la arteria pulmonar mide 23 mm. Resto de grandes vasos mediastínicos de calibre y trayecto conservado. Ateromatosis de vasos supraaórticos. Corazón de tamaño normal. Moderada calcificación coronaria. Superficies pleurales y pericardio sin alteraciones. Árbol traqueo-bronquial principal permeable, con pequeño traqueocele sin cambios. No se observa imágenes de condensación ni nódulos mayores de 4 mm. Persisten las tenues opacidades reticulares subpleurales en segmento lateral del lóbulo medio y segmento lingular inferior y, en menor medida, en los lóbulos inferiores, sin variación significativa. No se observa panal. No se observan linfonodos mediastínicos aumentados de tamaño. Esqueleto torácico sin lesiones traumáticas ni infiltrativas evidentes. Pequeña hernia hiatal. Calcificaciones mamarias puntiformes. Pequeño nódulo con densidad tejido adiposo en el espesor de músculos intercostales del sexto espacio lateral izquierdo, de 17 x 8 mm, sin cambios.

Impresión:
Válvula aórtica bicúspide, con avanzada esclerosis cálcica. No se demostró placa de alto riesgo en la aorta ascendente. Ateromatosis calcificada aórtica y de vasos coronarios. Leves cambios fibróticos pulmonares bilaterales, sin cambios.